Informe de TC de tórax

Descripción de hallazgos:
En el territorio vascular pulmonar no se observan defectos de llene que sugieran tromboembolismo. El tronco de la arteria pulmonar es de calibre normal al igual que las cavidades derechas. Leve condensación subpleural basal posterior bilateral y banda atelectásica en el lóbulo inferior izquierdo. No se observa derrame pleural. Aorta de calibre normal. Corazón de tamaño conservado.

Impresión:
Examen negativo para tromboembolismo pulmonar. Leve condensación subpleural basal posterior bilateral de aspecto atelectásico.